TC de tórax

Hallazgos:
Árbol tráqueo-bronquial principal permeable. Pulmones bien insuflados, sin sombras de condensación ni nódulos. No se observa derrame pleural. Linfonodos mediastínicos de hasta 7 mm en localizaciones precarinal, aortopulmonar y paracardiaco. Corazón de tamaño normal. Grandes vasos mediastínicos de trayecto y calibre normal. Calcificaciones parietales aorticas. Incidentalmente se identifica difusa disminución de la atenuación del parénquima hepático. Cambios post quirúrgicos en la mama izquierda.

Impresión:
Ateromatosis calcica de la aorta. Esteatosis hepática difusa